Descripción de hallazgos: Árbol tráqueo-bronquial principal permeable. Grandes vasos mediastínicos de trayecto y calibre normal. Pulmones bien insuflados, sin sombras de condensación. Nódulos pulmonares (2) de 2 mm en el segmento apical del lóbulo superior derecho. Nódulo pulmonar de 3 mm en el segmento anterior del lóbulo superior izquierdo. Nódulo pulmonar de 8 mm en la língula. Nódulos (2) de 4 mm en segmentos basales del lóbulo inferior izquierdo. Se observan dos nódulos pulmonares izquierdos completamente calcificados, el mayor de ellos en el segmento basal lateral, de 6 mm, de aspecto benigno. No se observa derrame pleural. No se observa linfonodos mediastínicos aumentados de tamaño. Linfonodos hiliares izquierdos calcificados. Corazón de tamaño normal.
Impresión diagnóstica: Nódulos pulmonares bilaterales de naturaleza indeterminada. .